Tomografía computada de tórax

Hallazgos:
Árbol traqueo-bronquial principal permeable, con leve engrosamiento de las paredes bronquiales. Pulmones sin imágenes de condensación. Pequeños nódulos centrolobulillares pulmonares bilaterales, sólidos y subsólidos, algunos de ellos cavitados, predominan en la periferia de los lóbulos superiores, los de mayor tamaño de hasta 9 mm. Nódulo sólido de 9 mm en la periferia del segmento anterior del lóbulo superior derecho (imagen 190). Extenso enfisema pulmonar centrolobulillar y paraseptal de predominio en segmentos superiores. Bulas subpleurales apicales de hasta 39 mm. Leve engrosamiento pleuropulmonar apical y posterior derecho. Superficie pericárdica sin alteraciones. Corazón de tamaño normal. Grandes vasos mediastínicos de trayecto normal. Extensa ateromatosis del arco aórtico y de arterias coronarias. Dilatación sacular izquierda del arco aórtico de aproximadamente en 7 x 22 mm. Adenopatías mediastínicas prevasculares, subaórticas, paraaórticas y paratraqueales inferiores derechas, estas últimas de hasta 20 mm, adenopatías hiliares izquierdas de hasta 11 mm. Múltiples imágenes óseas de tipo mixto en cuerpos vertebrales, escápulas y arcos costales bilaterales. Imagen lítica de 17 mm en el aspecto anterior del cuerpo esternal, con disrupción de la cortical. Masa de partes blandas expansiva con osteólisis de la apófisis espinosa de T12, mide aproximadamente 35 mm de diámetro.

Impresión diagnóstica:
Moderado enfisema pulmonar. Pequeños nódulos pulmonares bilaterales, que por sus características, son sugerentes de una histiocitosis de células de Langerhans. Adenopatías mediastínicas bilaterales e hiliares izquierdas. Ateromatosis aortocoronaria. Pequeño aneurisma sacular del arco aórtico. Numerosas lesiones óseas líticas y escleróticas de aspecto agresivo, con una masa de partes blandas en los elementos posteriores de T12, que pueden corresponder a implantes secundarios o a compromiso óseo por mieloma.